Informe de TC de tórax
Descripción de hallazgos: Adecuado contraste de arteria pulmonar y ramas principales. No se observa defectos de llene sugerentes de trombos. Tronco de la arteria pulmonar de calibre normal, mide aproximadamente 21 mm. Corazón de tamaño normal, con una relación VD-VI menor a uno. No se obtuvo representación de las vena subclavia derecha. Leve aumento de densidad del tejido adiposo de la región axilar derecha, sugerente de edema. Aorta torácica permeable y de calibre normal. Linfonodos mediastínicos de tamaño normal. Vía aérea principal permeable. No se observa imágenes de condensación, derrame pleural ni neumotórax.
Impresión diagnóstica: Examen sin evidencias de tromboembolismo pulmonar. Examen no diagnóstico para descartar trombosis de vena subclavia.